HALLAZGOS: Examen técnicamente adecuado, con buena opacificación de la arteria pulmonar y sus ramas. No se observan defectos de llene en el árbol arterial pulmonar compatibles con trombos. Tronco de la arteria pulmonar de 22 mm de diámetro. Cámaras cardiacas de tamaño conservado, con relación VD/VI < 1. No se observa derrame pericardico. Grandes vasos mediastínicos sin alteraciones. No se observan linfonodos mediastínicos aumentados de tamaño. Moderado derrame pleural asociado a focos de condensacion atelectasicos de ambos lóbulos inferiores. Nódulos pulmonares bilaterales distribuidos al azar de hasta 3 mm. Árbol traqueo-bronquial principal permeable. Cuff de tubo traqueal hiperinsuflado y extremo distal del tubo insinuado en bronquio fuente izquierdo. Cateter de reservorio pectoral izquierdo con extremo insinuado en vena azigos. Cateter venoso yugular derecho con extremo en vena cava superior. Esófago dilatado, con contenido liquido. Esqueleto torácico sin lesiones traumáticas ni infiltrativas evidentes.
IMPRESIÓN: Examen sin evidencias de tromboembolismo pulmonar. Moderado derrame pleural asociado a focos de condensacion atelectasicos de ambos lóbulos inferiores. Nódulos pulmonares bilaterales distribuidos al azar, inespecificos. Cuff de tubo traqueal hiperinsuflado y extremo distal del tubo insinuado en bronquio fuente izquierdo. Cateter de reservorio pectoral izquierdo con extremo insinuado en vena azigos. Esófago dilatado, con contenido liquido.